TC de tórax
Hallazgos: Árbol tráqueo bronquial principal permeable. No se observa foco de condensación. En segmento apico-posterior del lóbulo superior izquierdo se identifica una banda parenquimatosa con un nódulo ovoideo bien delimitado de 6 mm, sin cambios desde 2016, de aspecto residual. No se observa otros nódulos. Superficies pleurales y pericardio sin alteraciones. Corazón de tamaño normal. Grandes vasos mediastínicos de calibre y trayecto conservados. Ateromatosis aortocoronaria. No se observa linfonodos mediastínicos mayores de 10 mm. Adyacente a unión gastroesofágica se observa estructuras vasculares tortuosas compatibles con várices periesofágicas. Esqueleto torácico sin lesiones líticas ni infiltrativas evidentes.
Impresión diagnóstica: Examen sin evidencia de diseminación intratorácica de primario conocido. Ateromatosis aortocoronaria.